TC DE TÓRAX

DESCRIPCIÓN DE HALLAZGOS:
Vía aérea central permeable. Con las escasas secreciones traqueales. Foco de condensación - atelectasica subpleural de la língula. Retículo subpleural asociado a bronquiectasias por tracción de predominio en ambas bases. Bandas atelectásicas bibasales, língula y lóbulo medio. Escaso enfisema centroacinar. No se observan nódulos pulmonares mayores de 5 mm. Superficies pleurales sin alteraciones. Corazón de tamaño normal. Calcificaciones de las arterias coronarias y del plano valvular aórtico. No se observa derrame pericárdico. Grandes vasos mediastínicos de trayecto calibre normales. Placas de ateroma cálcicas aórticas y de troncos supraaórticos. Adenopatía infracarinal de 11 mm no se observan otras adenopatías mediastínicas ni axilares. Cálculo de 10 mm de la vesícula biliar. Atrofia del lóbulo izquierdo del hígado. Divertículos en los segmentos visibles del colon, sin signos de complicación. Filtro de vena cava infrarrenal con extremo proximal a nivel de la emergencia de las venas renales. Lesiones exofíticas de ambos riñones no caracterizables. Cambios degenerativos de la columna dorsolumbar. No se observa lesiones óseas destructivas.

IMPRESIÓN DIAGNÓSTICA:
Pequeño foco de condensación - atelectasica subpleural de la língula. Retículo subpleural asociado a algunas bronquiectasias por tracción. Puede estar en contexto de cambios fibróticos. Mínimo enfisema pulmonar. Pequeña adenopatía infracarinal, inespecífica. Ateromatosis aortocoronaria y de troncos supraaórticos. Colecistolitiasis.